TC de tórax
Hallazgos: Árbol traqueo-bronquial principal permeable. No se observa focos de condensación. Algunas áreas de opacidad en vidrio esmerilado asociado a leve engrosamiento septales interlobulillares y opacidades reticulares, con escasas bronquioloectasias que se ubican principalmente en la periferia de los lóbulos inferiores. Atelectasias subsegmentarias lingulares, en lóbulo medio y bibasales. Nódulos pulmonares izquierdos calcificados, el mayor en el segmento apicoposterior, de aspecto benigno. Nódulo de 3 mm en segmento basal posterior del lóbulo inferior izquierdo. Focos de engrosamiento pleural ubicados en el segmento basal posterior del lóbulo inferior izquierdo, que miden hasta 13 mm, parcialmente calcificado. Corazón de tamaño normal. Leve cantidad de líquido pericárdico. Grandes vasos mediastínicos de trayecto y calibre normales. Algunas calcificaciones parietales de la aorta. No se observan linfonodos mediastínicos aumentados de tamaño. Esqueleto torácico sin lesiones destructivas ni traumáticas. Espondilosis dorsal. Nódulo denso de 9 mm en el lóbulo tiroideo derecho. Hernias diafragmáticas posteriores con contenido adiposo.
Impresión diagnóstica: Escasos cambios fibróticos pulmonares bibasales.